TOMOGRAFÍA COMPUTADA DE TÓRAX

HALLAZGOS:
Vía aérea principal permeable, con dilatación e irregularidad la pared de la tráquea y bronquios principales. Bronquiectasias cilíndricas en los lóbulos inferiores. No se observa focos de condensación. Mínimo enfisema pulmonar centrolobulillar. No se identifica nódulos pulmonares sospechosos. Tenues opacidades reticulares y lineales en la periferia del lóbulo medio y lóbulo inferior derecho, inespecíficas. Derrame pleural laminar bilateral, mayor a izquierda. Grandes vasos mediastínicos permeables y de calibre conservado. Corazón de tamaño normal. Linfonodos cervicales inferiores bilaterales, supraclaviculares izquierdos, prevasculares, paratraqueales superiores e inferiores bilaterales, subcarinales, paracardíacos derechos e hiliares bilaterales aumentados de tamaño hasta 17 mm. Nódulo de 11 mm en el aspecto lateral de la región mamaria izquierda. Secuela traumática en clavícula derecha. No se observa lesiones óseas infiltrativas.

IMPRESIÓN:
Adenopatías supraclaviculares izquierdas, cervicales inferiores, mediastínicas e hiliares bilaterales, que pueden estar en contexto de síndrome linfoproliferativo. Mínimo derrame pleural bilateral. Dilatación del árbol bronquial principal y bronquiectasias en lóbulos inferiores. Leve enfisema pulmonar.